TC de tórax
Hallazgos: Tráquea y bronquios fuentes permeables, ocupación parcial por secreciones del bronquio para el lóbulo superior izquierdo. Tubo traqueal a 20 mm de la carina. Extensos focos de condensación parcheados que comprometen ambos campos pulmonares, principalmente perihiliares izquierdos y en el lóbulo inferior derecho, se acompañan de focos de vidrio esmerilado, también parcheados predominantemente periféricos en los lóbulos superiores. El foco condensación izquierdo destaca por su tamaño y morfología masiforme, cruza la cisura mayor, determina amputación de las ramas de la arteria pulmonar para el lóbulo superior y de la vena pulmonar superior izquierda, así como disminución de calibre del bronquio para dicho lóbulo, además en la periferia presenta densidad heterogénea. Leve engrosamiento septal liso en el lóbulo superior izquierdo. Derrame pleural bilateral moderado, con densidad de agua, sin signos de loculación. Grandes vasos mediastínicos permeables. Dilatación del tronco de la arteria pulmonar, mide 33 mm. Corazón de tamaño aumentado, por leve dilatación de las cámaras derechas. No se observa derrame pericárdico. Catéter central derecho con extremo distal en vena cava superior. No se observan linfonodos mediastínicos mayores de 10 mm. Signos de edema del tejido adiposo de la pared torácica inferior. Acuñamientos de cuerpos vertebrales dorsales medios e inferiores y lumbares superiores. Secuelas de fracturas costales anteriores bilaterales.
Impresión: Neumonía multifocal. Las características del foco condensación del pulmón izquierdo plantean el diagnóstico diferencial de infección fúngica angioinvasiva. Derrame pleural bilateral moderado. Dilatación de la arteria pulmonar. Dilatación de cámaras cardíacas derechas.